TOMOGRAFÍA COMPUTADA DE TÓRAX

HALLAZGOS:
Vía aérea principal permeable. Bronquio traqueal para el segmento apical del lóbulo superior derecho. No se observa focos de condensación ni nódulos pulmonares de carácter sospechoso. No se identifica derrame pleural. Grandes vasos mediastínicos permeables y de calibre conservado. Corazón de tamaño normal, no se observa derrame pericárdico. No se observa adenopatías. Pequeña hernia hiatal por deslizamiento. Esqueleto torácico sin lesiones destructivas. Atrofia de la musculatura paravertebral inferior izquierda dorsal.

IMPRESIÓN:
Sin evidencias de diseminación secundaria. Pequeña hernia hiatal.